Informe de TC de tórax

Descripción de hallazgos:
Vía aérea principal permeable. Parénquima pulmonar sin imágenes de condensación. Nódulos pulmonares bilaterales sólidos descritos en tomografía previa, la mayoría han aumentado de tamaño. A modo de ejemplo : un nodulo del lóbulo inferior derecho que media 10 mm, actualmente mide 15 mm de diámetro (imagen 79). Masa pulmonar en la región basal del lóbulo inferior izquierdo, de contornos lobulados, mide aproximadamente 35mm en su diámetro mayor (tomografía previa nódulo de 27mm). No se observa derrame pleural ni neumotórax. Adenopatia hiliar izquierda de 17 x 12 mm, adyacente al bronquio segmentario basal posterior, no visible en examen previo. Adenopatías subcarinales, la mayor de ellas de 18 mm, ) 4 mm en tomografía previa). Grandes vasos mediastínicos de trayecto y calibre normal. Corazón de tamaño normal.

Impresión diagnóstica:
Aumento de tamaño de nódulos pulmonares bilaterales, compatibles con implantes secundarios Adenopatías hiliares izquierdos y mediastínicoass subcarinales .